Tomografía computada de tórax
Hallazgos: Aorta torácica sin estenosis, aneurismas ni disecciones. Dilatación del tronco arterial pulmonar, mide 38 mm. Resto de grandes vasos mediastínicos de trayecto y calibre normal. No se identifican defectos de llene del árbol arterial pulmonar en este estudio no dirigido. Corazón aumentado de tamaño, con prominencia del ventrículo derecho. Leve derrame pericárdico. Superficie pleural sin alteraciones. Masa del mediastino posterior, infracarinal, mide 70 x 60 x 77 mm y se extiende al hilio pulmonar derecho, disminuyendo levemente de calibre de los bronquios. Múltiples adenopatías mediastínicas de hiliares derechas de hasta 15 mm Tráquea y bronquios principales permeables. Leve engrosamiento bronquial bilateral. Enfermedad pulmonar difusa fibrosante caracterizada por bronquiectasias y bronquiolectasias por tracción y retículo intralobulillar de predominio periférico y basal. Foco de condensación en la en el segmento todos superior del lóbulo inferior derecho. Moderado enfisema pulmonar centrolobulillar y paraseptal, de predominio en lóbulos superiores. No se observan lesiones óseas de aspecto metastásico.
Impresión diagnóstica: Enfermedad pulmonar difusa con algunos elementos de fibrosis sin claro patron de uip, puede corresponder a nsip fibrosa. Foco de condensación del lóbulo inferior derecho. Masa de mediastino posterior e hiliar derecho, asociado a adenopatias hiliares y mediastinicas. Considerar en diagnostico diferencial origen neoplasico pulmonar con extension hiliar y mediastinica ipsilateral. No se puede descartar un foco de condensacion pulmonar y masa mediastinica de otro origen. Se sugiere estudio dirigido. Signos de hipertensión pulmonar. Leve derrame pericárdico.